Hallazgos: Nódulo de 13 mm de diámetro en el segmento anterior del lóbulo superior derecho (medía 11 mm en control previo). Nódulo de 7 mm de diámetro en el segmento lingular superior del lóbulo inferior izquierdo, adyacente a la línea mediastínica anterior, no visible en exámenes previos. Nódulo de 6 mm de diámetro en el segmento basal medial del lóbulo inferior derecho. No es comparable con TAC previos puesto que dicho segmentos en esos controles se observaban condensados por atelectasia pasiva. Ha desaparecido el nódulo en el segmento basal posterior del lóbulo inferior derecho visible en TAC previo. El árbol traqueobronquial principal se observa permeable. Las estructuras vasculares mediastínicas no presentan alteraciones. Catéter de quimioterapia en vena cava superior. Cámaras cardíacas de tamaño normal. No se observa derrame pleural. No se observa derrame pericárdico.
Impresión diagnóstica: Nódulos pulmonares bilaterales. El del lóbulo superior derecho ha aumentado de tamaño. Ha aparecido un nódulo pulmonar en el lóbulo superior izquierdo. Nódulo del segmento basal medial del lóbulo inferior derecho no comparable con exámenes previos.